Tomografía computada de tórax
Descripción de hallazgos: Aorta torácica ascendente de calibre conservado. Ateromatosis cálcica de aorta descendente y arco aórtico, similar a estudio previo. Cambios postquirúrgicos de pseudoaneurisma aórtico tratado con endoprótesis de aorta descendente ubicada inmediatamente distal a la arteria subclavia izquierda hasta la altura de T8. No se observan imágenes de endoleaks ni sangrado activo a este nivel. No se observan flaps de disección ni hematomas intramurales actuales. Tronco de la arteria pulmonar de 24 mm de diámetro. Corazón de tamaño normal. Linfonodos mediastínicos de tamaño normal. Derrame pleural laminar izquierdo. Árbol traqueo-bronquial principal permeable. Pulmones adecuadamente insuflados. Foco de vidrio esmerilado en el segmento apical del LSD, de naturaleza inespecífica. Atelectasias pasivas de segmentos basales. Leve enfisema paraseptal y centrolobulillar, de predominio de los lóbulos superiores. Hernia diafragmática postero lateral izquierda, con contenido adiposo retroperitoneal. Sin cambios.
Impresión diagnóstica: Cambios postquirúrgicos de pseudoaneurisma aórtico tratado con endoprótesis de aorta descendente sin evidencia de endoleaks ni sangrado activo. Derrame pleural laminar izquierdo asociado a atelectasia pasiva de segmentos basales. Foco de vidrio esmerilado en el segmento apical del LSD, de naturaleza inespecífica. Resto del examen sin cambios.